TC de tórax

Descripción de hallazgos:
Árbol traqueo bronquial principal permeable, con escasa secreción en tráquea superior y algunas impactaciones mucosas en la vía aérea distal. Leve dilatación bronquial cilíndrica bilateral de predominio basal. No se observan focos de condensación. Han aparecido varios nódulos pulmonares sólidos redondeados bilaterales de distribución aleatoria, de distintos tamaños, en todos los lóbulos, los mayores en el lóbulo inferior derecho, de hasta 7 mm en el segmento basal lateral. Leve enfisema pulmonar paraseptal y centrolobulillar. Superficies pleurales y pericardio sin alteraciones. Corazón de tamaño normal. Grandes vasos mediastínicos de trayecto y calibre normales, permeables. No se observan linfonodos mediastínicos aumentados de tamaño. Reservorio de quimioterapia en región pectoral derecha con catéter ubicado en vena cava superior. Esqueleto torácico sin lesiones de carácter agresivo. Hemangiomas en cuerpos vertebrales dorsales. Glándula tiroides levemente aumentada de tamaño, con nódulos hipodensos pequeños en su interior.

Impresión:
Aparición de nódulos pulmonares bilaterales, que pueden corresponder a implantes secundarios. Enfisema pulmonar. Algunas bronquiectasias bilaterales. Bocio leve.